Hallazgos: Árbol traqueo-bronquial principal permeable. Divertículo traqueal superior posterolateral derecho. No se observan focos de condensación, opacidades en vidrio esmerilado ni nódulos pulmonares mayores de 5 mm. Superficies pleurales y pericardio sin alteraciones. Corazón de tamaño normal. Grandes vasos mediastínicos permeables, de trayecto y calibre normales. Ateromatosis calcificada del arco aórtico. No se observan linfonodos mediastínicos aumentados de tamaño. Esqueleto torácico sin lesiones de aspecto agresivo.
Impresión: Examen sin evidencia de neumonía. Ateromatosis aórtica leve.